Informe de TC de tórax
Hallazgos: Se logra adecuado contraste de arteria pulmonar y ramas segmentarias. Múltiples defectos de llene compatibles con trombos en todas las ramas arteriales lobares, excepto la rama para el lóbulo medio y que se extienden a las ramas segmentarias. Arteria pulmonar de calibre normal, mide 27 mm. Cámaras cardiacas de tamaño normal, sin desviación de septo y con relación VD/VI menor a 1. Árbol tráqueo-bronquial principal permeable. Grandes vasos mediastínicos de trayecto y calibre normales. Opacidad parenquimatosa periférica con halo de vidrio esmerilado en segmento posterior del lóbulo superior derecho. No se observa derrame pleural. Nódulo sólido tiroideo derecho de 33 mm. No se observa linfonodos mediastínicos aumentados de tamaño.
Impresión: Tromboembolismo pulmonar central y periferico sin signos de sobrecarga ventricular derecha. Opacidad pulmonar del lóbulo superior derecho que puede corresponder a infarto o a foco hemorrágico pulmonar. Nódulo tiroideo derecho.